Tomografía computada de tórax

Hallazgos:
Dos nódulos de alrededor de 4 mm presentes en el segmento ápico posterior del lóbulo superior izquierdo y que no han variado significativamente respecto a control previo. Un nódulo de 4 mm en el segmento anterior del lóbulo superior derecho, ya presente en estudio previo, sin variaciones significativas. Un nódulo de aproximadamente 5 mm en segmento medial del lóbulo medio, sin variación. Pequeño nódulo parcialmente calcificado de 2 mm en segmento basal posterior de lóbulo inferior izquierdo, estable. No hay derrame pleural. No observo neumotórax. En el mediastino no se observa adenopatías. Árbol traqueo bronquial principal permeable. Corazón de tamañao normal, pericardio fino, sin derrame.

Impresión:
Control de Ca de recto, asociado a nódulos pulmonares, los cuales no han variado respecto a control previo disponible.